Tomografía computada de tórax
Descripción de hallazgos: Vía aérea central permeable. Tubo endotraqueal a aproximadamente 3.5 cm de la carina. Extensas opacidades de relleno alveolar y áreas en vidrio esmerilado pulmonares bilaterales de predominio peribroncovascular. Leve derrame pleural bilateral. No se observa neumotórax. Grandes vasos mediastínicos de calibre y trayecto conservados. Corazón aumentado de tamaño. Linfonodos cervicales y mediastínicos bilaterales aumentados de tamaño hasta 12 mm. Catéter venoso yugular izquierdo, con extremo en vena cava superior. Sonda enteral con extremo infradiafragmático.
Impresión: Focos de relleno alveolar y opacidades en vidrio esmerilado bilaterales, posiblemente de naturaleza infecciosa. Leve derrame pleural bilateral. Adenopatías cervicales y mediastínicas.